Hallazgos: Tráquea y bronquios principales derecho e izquierdo permeables. Cercano al origen del bronquio para el lóbulo inferior derecho se observa colapso focal luminal, recuperando el calibre habitual hacia distal. No se observan colecciones ni neumomediastino adyacentes. Tenues áreas de vidrio esmerilado parcheado en lóbulo inferior derecho en región paravertebral y peribroncovascular, con compromiso predominante del segmento basal posterio. Asocia la presencia de contenido endobronquial denso, posiblemente hemático. Atelectasias subsegmentarias basales derechas. No se identifican focos de condensación ni nódulos sospechosos. Pericardio sin alteraciones. No se aprecia derrame pleural ni neumotórax. Corazón de tamaño normal. Grandes vasos mediastínicos de trayecto y calibre normales. No se observan linfonodos mediastínicos aumentados de tamaño. Fractura consolidada del arco posterior de T9. Fractura antigua del cuerpo vertebral de T3.
Impresión diagnóstica: Focos de contusión pulmonar en el lóbulo inferior derecho. Colapso focal del lumen para el bronquio del lóbulo inferior derecho con recuperación del lumen hacia distal. Se sugiere controlar. Fracturas antiguas del arco costal posterior derecho de T9 y del cuerpo vertebral de T3.